INFORME DE TC DE TÓRAX
HALLAZGOS: Vía aérea principal permeable. Leve derrame pleural a izquierda. Condensación - atelectasia basal izquierda. Atelectasias segmentarias y subsegmentarias bibasales. Leve enfisema pulmonar paraseptal. Marcapasos pectoral izquierdo con extremos de electrodos en orejuela derecha, VD y VI a través del seno coronario. Corazón aumentado de tamaño. No se observa derrame pericárdico. Engrosamiento pericárdico anterior, posiblemente post quirúrgico. Prótesis valvular aórtica. Calcificaciones aórticas y en arterias coronarias. Dilatación del tronco de la arteria pulmonar, mide 38 mm. No se observaron adenopatías. Alambres de esternotomía continuos. Finos electrodos epicárdicos. Colelitiasis. Leve cantidad líquido peritoneal perihepático. Calcificación en la cola pancreática. Aumento de densidad del tejido adiposo subcutáneo del hemiabdomen superior. Fracturas del octavo al 11º arcos costales laterales izquierdos, aspecto reciente, sin desplazamiento significativo de los segmentos óseos. Aparente secuela de fracturas costales anteriores izquierdas superiores.
IMPRESIÓN DIAGNÓSTICA: Fracturas costales izquierdas no desplazadas de aspecto reciente. Mínimo derrame pleural izquierdo. Condensación - atelectasia basal izquierda. Cardiomegalia. Signos de hipertensión pulmonar. Ateromatosis aortocoronaria. Mínima ascitis. Signos de edema del tejido adiposo subcutáneo del hemiabdomen superior.